HALLAZGOS:
Árbol traqueo-bronquial principal permeable. Opacidades nodulares derechas de hasta 5 mm, la mejor definida en el segmento anterior del lóbulo superior (imagen 53). Ascenso del hemidiafragma izquierdo con aspecto una parálisis. Bandas atelectásicas subsegmentarias en segmentos basales de lóbulo inferior izquierdo y língula. Superficies pleurales y pericardio sin alteraciones. Corazón de tamaño normal. Grandes vasos mediastínicos de trayecto y calibre normales. No se observan linfonodos mediastínicos aumentados de tamaño. En el mediastino anterior se identifica una lesión de contenido de partes que envuelve a la arteria subclavia izquierda y contacta la carótida común, arco aórtico, arteria pulmonar, tráquea y esófago. Mide 2.4 x 3.1 x 3.2 cm en el eje transversal, AP y longitudinal respectivamente Hacia distal, en el margen lateral de la pulmonar se observa una opacidad homogénea que puede corresponder a una colección residual postquirúrgica en cuyo espesor se observan algunos clips. Inferior al hilio izquierdo y contactando la pared del ventrículo y aurícula se observa una imagen de partes blandas heterogénea en el espesor del tejido adiposo, que mide 4,6 x 1,4 x 4.1 cm en los ejes anteroposterior, transversal y longitudinal respectivamente Esqueleto torácico sin lesiones traumáticas ni infiltrativas evidentes. Nódulo de 6 mm en el lóbulo tiroídeo izquierdo. Alambres de esternotomía contínuos.

IMPRESIÓN DIAGNÓSTICA:
Lesión de partes blandas en mediastino superior y lateral inferior izquierdo que debe corresponder a remanente o recidiva de su lesión tímica operada. Pequeños nódulos pulmonares de naturaleza indeterminada. Parálisis frénica izquierda.